Tomografía computada de tórax

Descripción de hallazgos:
Raíz aórtica de morfología tricúspide. Diámetros de la Raíz aórtica : Anillo de 25 mm Senos de valsalva de 49 mm. Union sinotubular 29 mm. Porcion sinusal de hasta 33 mm. Arco y segmento descendente de calibre normal, ramas principales permeables. Pulmones expandidos, no se reconoce nódulos ni masas sospechosos. Corazón de tamaño normal. Arteria pulmonar de calibre conservado. No se reconoce adenopatías.

Impresión diagnóstica:
Dilatación de la porción sinusal de la raíz aórtica. Leve ateroma no complicado de arco y segmento descendente.